TC DE TÓRAX
HALLAZGOS: Adecuada representación de la aorta torácica, que presenta cambios ateromatosos leves no complicados a nivel del arco, sin evidencia de disección, hematoma mural ni úlcera penetrante. Escasa opacificación de la arteria pulmonar, sin demostrar evidencia de tromboembolismo central. Corazón de tamaño conservado, sin dilatación de cavidades derechas. Pulmones poco insuflados, atelectasia pasiva de segmentos basales de ambos lóbulos inferiores, no hay opacidades sugerente de infarto pulmonar. Mínimo derrame pleural bibasal. Metaplasia adiposa subendocardica localizada en pared lateral concordante con secuelas de infarto no reciente. No hay adenopatías mediastínicas.
IMPRESIÓN: Examen negativo para síndrome aórtico agudo. Estudio subóptimo para territorio arterial pulmonar, en esta condiciones no se reconoce tromboembolismo central. Atelectasia pasiva en lóbulos inferiores, derrame pleural bibasal. Ateromatosis coronaria, secuela de infarto no reciente en la pared lateral del VI.